Informe de TC de tórax

Hallazgos:
Árbol tráqueo-bronquial principal permeable. Grandes vasos mediastínicos de trayecto y calibre normal. Pulmones bien insuflados, sin sombras de condensación ni nódulos. No se observa derrame pleural. Adenopatía paracardiaca de 2,4 cm. No se observan otras adenopatías mediastinicas. Corazón de tamaño normal. No se observa derrame pericardico.

Impresión:
Adenopatía paracardiaca